HALLAZGOS:
El nódulo del segmento basal posterior del lóbulo inferior derecho, de 3 mm de diámetro, no presenta cambios. El nódulo de 4 mm en el segmento basal lateral del lóbulo inferior izquierdo ha desaparecido, observándose a dicho nivel un bronquio subsegmentario pequeño, lo que posiblemente correspondía a un pequeño foco de impactación mucosa a ese nivel. Persiste un nódulo de 3 mm de diámetro en el segmento basal posterior del lóbulo inferior izquierdo, sin variaciones. En el segmento basal lateral del lóbulo inferior izquierdo ha aparecido un nódulo de 3 mm de diámetro, que impresiona corresponder a impactación mucosa. No han aparecido otras imágenes nodulares pulmonares. El árbol tráqueo-bronquial principal se observa permeable. Linfonodos mediastínicos menores de 1 cm de diámetro en el eje menor, sin variaciones. Placas ateromatosas calcificadas en el arco aórtico y aorta descendente. Cámaras cardíacas de tamaño normal. Calcificaciones en arterias coronarias.

IMPRESIÓN:
Pequeños nódulos pulmonares indeterminados. Pequeños nódulos pulmonares de naturaleza indeterminada, estables en tamaño. Otros tienen aspecto de impactación mucosa de vía aérea pequeña. Ateromatosis cálcica aorta y coronaria.